Hallazgos:
Tráquea y bronquios principales permeables. No observo neumotórax ni neumomediastino, tampoco derrame pleural. Pulmones bien insuflados, sin imagen de condensación, nódulos ni evidencia de enfermedad intersticial. Dispositivo marcapasos pared torácica superior izquierda, electrodos en la orejuela y región apical del ventrículo derechos. Corazón y grandes vasos mediastino de calibre y trayecto normal, moderada calcificación aórtica y coronaria. No se demostró adenopatías mediastínicas.

Impresión:
Ateromatosis cálcica aortocoronaria.